INFORME DE TC DE TÓRAX

DESCRIPCIÓN DE HALLAZGOS:
Árbol traqueo-bronquial principal permeable. Engrosamiento difuso de la pared traqueal y de bronquios principales con calcificaciones internas. Pulmones adecuadamente insuflados, sin imágenes de condensación. Múltiples nódulos menores de 5 mm en ambos campos pulmonares, mayores a derecha, la mayoría de ellas de contornos bien delimitados. Atelectasia lineal adyacente a la cisura menor. Leve reticulado subpleural posterior bilateral que cede parcialmente en prono. Superficies pleurales y pericardio sin alteraciones. Corazón de tamaño normal. Grandes vasos mediastínicos de trayecto y calibre normales. Ateromatosis aórtica y vasos supraaórticos. El tronco de la arteria pulmonar mide 27 mm. Catéter venoso central yugular derecho con extremo distal en vena cava superior. Linfonodos mediastínicos e hiliares de tamaño normal. Esqueleto torácico sin lesiones.

IMPRESIÓN DIAGNÓSTICA:
Pequeños nódulos pulmonares bilaterales inespecíficos. Leve reticulado subpleural posterior bilateral que puede estar contexto de una enfermedad intersticial inicial.